INFORME DE TC DE TÓRAX

HALLAZGOS:
Tráquea permeable. Disminución de volumen del pulmón derecho, con cambios quirúrgicos de varias segmentectomías descritas en exámenes previos, sin variaciones. Los nódulos pulmonares bilaterales presentes en exámenes previos no han variado en número ni tamaño, el mayor mide 6 mm en el lóbulo inferior derecho (imagen 118). No se observa derrame pleural. Grandes vasos del mediastino de calibre conservado, con calcificaciones parietales aórticas. Corazón de tamaño normal. No se observa adenopatías mediastínicas. Presencia de escaso tejido tímico en mediastino anterior. Secuelas de fracturas costales derechas. No se observan lesiones óseas destructivas.

IMPRESIÓN:
Examen sin variaciones significativas respecto a estudio previo.